Tomografía computada de tórax

Descripción de hallazgos:
Tráquea y vía aérea principal permeable. Pulmones adecuadamente insuflados. Moderado a severo Hidroneumotórax, con desplazamiento de las estructuras mediastínicas hacia contralateral, y colapso del pulmon remante izquierdo. Se observa contenido aéreo en el espesor del derrame pleural, sin imágenes sugerentes de tabicación. Tubo de drenaje en la región anterior del tercio medio del hemitórax izquierdo. Pequeño foco de condensación en la base del remanente pulmonar izquierdo (impresiona corresponder a segmento superior del lóbulo inferior izquierdo). Enfisema paraseptal bilateral de predominio apical. Adenopatías mediastínicos de hasta 12mm de diámetro mayor en ventana aorto-pulmonar. Grandes vasos mediastínicos de configuración habitual. Aorta torácica de calibre normal, con calcificaciones parietales.

Impresión diagnóstica:
Moderado-severo Hidroneumotórax izquierdo. Pequeño foco de condensación basal izquierdo. Enfisema paraseptal bilateral. Adenopatía mediastínica en ventana aorto pulmonar.